TC de tórax

Hallazgos:
Examen técnicamente adecuado, con buena opacificación de la arteria pulmonar y sus ramas. Se observa un defecto de llene parcial y central en la arteria de la rama segmentaria basal posterior izquierda y en el origen de la arteria para el lóbulo medio.. Tronco de la arteria pulmonar de 23 mm de diámetro. Cámaras cardiacas de tamaño conservado, con relación VD/VI < 1. Grandes vasos mediastínicos sin alteraciones. Ateromatosis aortica No se observan linfonodos mediastínicos aumentados de tamaño. Superficies pleurales y pericardio sin alteraciones. Árbol traqueo-bronquial principal permeable. No se observa sin imágenes de condensación ni nódulos > 4mm. Esqueleto torácico sin lesiones traumáticas ni infiltrativas. Desviación escoliotica al decúbito con convexidad a derecha. Espodilosis dorsal. Quistes renales bilaterales, el mayor a derecha.

Impresión:
Hallazgos compatibles con tromboembolismo pulmonar de aspecto agudo izquierdo, según lo descrito No se observan signos de sobrecarga de cavidades derechas. Ateromatosis aortica.